Tomografía computada de tórax
Descripción de hallazgos: Tráquea y bronquios principales permeables. Cambios fibrocicatriciales de ambos lóbulos superiores, y en menor medida en lóbulo medio, caracterizados por bandas parenquimatosas retráctiles, algunas parcialmente calcificadas, que determinan alteración de la arquitectura pulmonar con bronquiectasias cilíndricas y quísticas, sin cambio respecto a previos. Nódulo sólido de 5 mm subpleural en el segmento superior del LII (imagen 200), sin cambios. No han aparecido nuevas condensaciones ni nódulos pulmonares sospechosos. Resolución de neumotórax izquierdo. No se observa derrame pleural. Corazón de tamaño normal. Pericardio fino. Grandes vasos mediastínicos de trayecto y calibre normal. No se observa adenopatías mediastínicas. Pequeña hernia hiatal. Esqueleto torácico sin lesiones de aspecto agresivo. Nódulo mamario izquierdo de 7 mm, sin cambios. Dilatación de la vía biliar extrahepática de hasta 10 mm en el colédoco, sin cambios.
Impresión: Resolución de neumotórax izquierdo. Cambios fibrocicatriciales bilaterales sin cambios. Pequeña hernia hiatal. Resto sin cambios significativos que consignar.